Tomografía computada de tórax

Hallazgos:
Vía aérea principal permeable con leve engrosamiento parietal. Leve dilatación bronquial cilíndrica en los segmentos basales de ambos lóbulos inferiores. Nódulo de 10 mm en el segmento basal posterior izquierdo, de contorno bien delimitado y sin calcificaciones (Imagen 222). Nódulos calcificados en todos los lóbulos pulmonares con patrón de calcificación benigno, de hasta 6 mm. No se identifican focos de condensación. No se identifica la derrame pleural ni neumotórax. Corazón aumentado de tamaño a expensas de la aurícula izquierda. No se identifica derrame pericárdico. Calcificación en arterias coronarias. Como variante anatómica se identifica origen común del tronco braquiocefálico y arteria carótida común izquierda. Resto de los grandes vasos mediastínicos de trayecto y calibre normales. Calcificaciones parietales de la aorta y vasos supraaórticos. En la aorta ascendente no se observan placas de calcio. No se observan linfonodos mediastínicos aumentados de tamaño. Aumento de la cifosis dorsal, disminución difusa de la densidad ósea. No se identifican lesiones óseas traumáticas ni destructivas. Dilatación del tercio distal del esófago y contenido líquido.

Impresión:
Cardiomegalia. Nódulo pulmonar basal izquierdo indeterminado. Ateromatosis aortocoronaria y de vasos supraaórticos.